TC DE TÓRAX
DESCRIPCIÓN DE HALLAZGOS: Tráquea y bronquios principales permeables. Escasa secreciones traqueales. Moderado enfisema pulmonar centrolobulillar. Tenue vidrio esmerilado parcheado periférico en los lóbulos superiores, algo mayor a derecha. Nódulos sólidos subpleurales ovalados de hasta 8 mm bilaterales, con aspecto de linfonodos intrapulmonares. Otros nódulos sólidos menores de 5 mm del segmento apical del LSD, segmento posterior del LSD, segmento superior del LID, lateral del lóbulo medio y segmento basal lateral del LII. Quiste aislado de 5 mm del segmento basal lateral del LII. Bandas atelectásicas bibasales. No se observan focos de condensación. Superficies pleurales sin alteraciones. Corazón de tamaño normal. Calcificaciones coronarias. Pericardio fino. Grandes vasos mediastínicos de trayecto y calibre normal. Leve ateromatosis aórtica. No se observan linfonodos aumentados de tamaño. Esqueleto tóracico sin lesiones traumáticas ni destructivas.
IMPRESIÓN: Pequeños nódulos pulmonares bilaterales. Se sugiere control en 12 meses. Enfisema pulmonar. Tenues focos de vidrio esmerilado en lóbulos superiores, pudieran ser de origen inflamatorio. Ateromatosis aortocoronaria.